INFORME DE TC DE TÓRAX
HALLAZGOS: Válvula aórtica presenta fusión parcialmente calcificada entre los de los coronarios (válvula aórtica bicúspide tipo 1 de Sievers), la raíz aórtica presenta los siguientes diámetros: Anillo 31 Senos 43 Unión seno tubular 38. La aorta ascendente presenta dilatación simétrica, alcanza máximo a nivel del tronco arteria pulmonar mide 55,7 mm. Arco aórtico de calibre normal con origen convencional de los troncos supraaórticos. Aorta descendente torácica de calibre normal, tortuosa. Tráquea y bronquios principales permeables. Parénquima pulmonar de volumen y arquitectura normal, bronquiectasias cilíndricas en segmento posterior del lóbulo superior derecho, sin engrosamiento parietal ni impactación mucosa. Superficies pleurales, pericardio sin alteraciones.
IMPRESIÓN: Válvula aórtica bicúspide, con moderada esclerosis calcificada. Dilatación de la raíz aórtica con diámetro máximo de 43 mm. Dilatación de la aorta ascendente con diámetro máximo 55 mm. Bronquiectasias lóbulo superior derecho.